Tomografía computada de tórax

Descripción de hallazgos:
Tubo endotraqueal con extremo distal en la carina. Contenido hipodenso en bronquio fuentes y bronquios segmentarios, lo que determina atelectasia distal. Pulmones poco insuflados. Extensas opacidades de relleno alveolar en lo segmentos posteriores de los lóbulos superiores y prácticamente la totalidad de los lóbulos inferiores. Moderado derrame pleural bilateral, con contenido hemático a derecha. No se observa signos de sangrado activo. Grandes vasos mediastínicos permeables. Disminución de calibre de la vena cava superior dado por líquido laminar hemático del mediastino. No se observa colecciones mediastínicas delimitadas. Aorta elongada, con extensas placas de ateroma parcialmente calcificadas. Pequeña imagen lineal hipodensa endoluminal en arteria subclavia derecha, sugerente lesión vascular posiblemente postinstrumentalización. Corazón de tamaño normal, con una imagen sólida de 14 mm en el lumen del ventrículo derecho. Moderado derrame pericárdico. Calcificaciones en arterias coronarias. No se observan linfonodos mediastínicos mayores de 10 mm. Tubos de circulación extracorpórea con extremos en vena cava inferior y en aorta. Tres tubos de drenaje con extremo en la región paracardíaca derecha y mediastino anterosuperior. Aumento de densidad y leve enfisema de las partes blandas de la pared torácica. Catéter venoso yugular derecho con extremo en vena cava superior. Suturas metálicas de esternotomía continuas. Fracturas bilaterales de arcos costales anteriores, mínimamente desplazadas, con cabalgamiento de la fractura del séptimo arco costal anterior izquierdo.

Impresión:
Focos de condensación multifocales que pudieran ser de origen hemorrágico o neumónico. Hemotórax derecho y moderado derrame pleural izquierdo. Obstrucción bronquial de lóbulos inferiores y lóbulo medio con atelectasia distal, posiblemente por tapón mucoso Moderado derrame pericárdico. Imagen endoluminal del ventrículo derecho que pudiera corresponder a trombo. Fracturas costales bilaterales. Edema y enfisema de las partes blandas de la pared toraco-abdominal.